TC de tórax

Hallazgos:
Tráquea y bronquios principales permeables. Traqueostomía bien posicionada, a 60 mm de la carina. Han regresado casi completamente las imágenes de condensación en todos los segmentos pulmonares, persistiendo tenue vidrio esmerilado de predominio en los lóbulos superiores y los cambios fibróticos pulmonares perbroncovasculares de base de predominio inferior, ya conocidos. También persisten los quistes pulmonares bilaterales. Neumotórax loculado anterior derecho, sin cambios. Ha aparecido leve neumotórax a izquierda. También se ha resuelto el derrame pleural bilateral. Corazón de tamaño normal. No se observa derrame pericárdico. No hay variaciones significativas en el diámetro aórtico, en la extensión de la disección conocida ni en el compromiso de la arteria carótida común derecha. Se identifica trombosis parcial del falso lumen en el arco aórtico distal. Los diámetros máximos aórticos en sus porciones ascendente y descendente se mantienen sin variaciones, miden 33 mm y 30 mm, respectivamente. Resto de los grandes vasos mediastínicos de calibre y trayecto normales. No han aparecido linfonodos mediastínicos ni hiliares aumentados de tamaño. Esqueleto torácico sin lesiones traumáticas ni infiltrativas evidentes. Aumento de volumen y densidad de las partes blandas de la región cervical inferior derecha, en relación a sitio de inserción de un antiguo catéter de ECMO, de menor tamaño, sin signos de sangrado activo. También se identifica compresión y signos de trombosis de la yugular interna derecha distal adyacente al hematoma. Catéter venoso epicutáneo derecho, con extremo distal insinuado en aurícula derecha. Sonda enteral avanzada la segunda porción duodenal.

Impresión:
Enfermedad pulmonar intersticial fibrótica, con regresión casi completa de las condensaciones descritas previamente. Resolución del derrame pleural bilateral. Disección aórtica con trombosis parcial del falso lumen y compromiso de carótida común derecha, sin cambios significativos. Disminución de tamaño del hematoma cervical inferior derecho, sin sangrado activo. Resto del examen sin variaciones significativas.